Hallazgos: Árbol traqueo - bronquial principal permeable. No se observa focos de condensación ni nódulos de aspecto sospechoso. Opacidad en vidrio esmerilado periférico en banda con respeto subpleural del lóbulo medio y , en menor medida, en segmentos basal posterior del lóbulo inferior izquierdo. Superficies pleurales y pericardio sin alteraciones. Corazón de tamaño normal. Grandes vasos mediastínicos de trayecto y calibre normal. Placas de ateroma parcialmente calcificadas parietales aórticas y en troncos supraaórticos, algunas de superficie irregular en la aorta descendente. Adenopatías paravertebrales bajas izquierdas descritas en examen previo, sin cambios. No observo otros linfonodos mediastínicos mayores a 10 mm. Esqueleto torácico sin lesiones óseas traumáticas ni destructivas. Reservorio de quimioterapia subcutáneo pectoral derecho, con extremo distal de catéter en vena cava superior.
Impresión diagnóstica: Adenopatías paravertebrales izquierdas, estables. Aparición de focos de vidrio esmerilado pulmonares bilaterales, inespecíficos. Ateromatosis aórtica.